Informe de TC de tórax

Hallazgos:
Árbol tráqueo bronquial principal permeable. Persiste el foco de condensación heterogéneo hipodenso asociado a extenso vidrio esmerilado en el lóbulo inferior derecho, de mayor tamaño, actualmente comprometiendo además el lóbulo medio y el segmento posterior del lóbulo superior. Engrosamiento del intersticio periférico y peribroncovascular derecho. Tenue opacidad en vidrio esmerilado del lóbulo inferior izquierdo asociado a algunas atelectasias subsegmentarias. Cambios de aspecto cicatricial con calcificaciones en ápice pulmonar izquierdo, sin cambios. Derrame pleural derecho de discreta menor cuantía, con aumento de tamaño del lóculo de la cisura menor, asociado a engrosamiento y realce de la pleura adyacente. Derrame pleural laminar izquierdo, de menor cuantía que en examen previo. Corazón de tamaño normal. Pericardio sin alteraciones. Grandes vasos mediastínicos de trayecto conservados. Trombo central y dilatación de venas subclavia y axilar izquierdas. Catéter venoso central subclavio derecho con extremo distal en aurícula derecha. Persisten las adenopatías supraclaviculares, axilares derechas, paratraqueales superiores e inferiores bilaterales, subcarinales, hiliares y paracardíacas derechas, algunas de menor tamaño y otras de mayor tamaño que en examen previo, con centro hipodenso de aspecto necrótico a nivel supraclavicular y axilar derecho. No se observan lesiones óseas destructivas.

Impresión:
Derrame pleural derecho complicado, con signos sugerentes de empiema. Derrame laminar izquierdo. Extenso foco de condensación y compromiso intersticial pulmonar derecho, de mayor cuantía que en examen previo. Adenopatías supraclaviculares, axilares y mediastínicas bilaterales. Trombosis venosa subclavia y axilar izquierda de aspecto reciente.